Tomografía computada de tórax

Hallazgos:
Vía aérea principal permeable, con engrosamiento difuso de las paredes. Severo enfisema pulmonar de predominio centrolobulillar, con bulas en los lóbulos superiores. No se observa focos de condensación. Persisten nódulos y opacidades nodulares pulmonares bilaterales, la mayoría calcificadas, especialmente en el lóbulo superior derecho sin cambios significativos en sus características ni en su tamaño. La opacidad focal de 14 mm el segmento apicoposterior de lóbulo superior izquierdo no ha variado de tamaño. No se observa nódulos sospechosos ni derrame pleural. Grandes vasos mediastínicos de calibre conservado. Calcificaciones parietales aórticas. Corazón de tamaño conservado. No se observa derrame pericárdico. Calcificaciones en arterias coronarias. Linfonodos mediastínicos de tamaño normal, algunos calcificados. Aumento de tamaño difuso de la glándula tiroides, con nódulos bilaterales y calcificaciones gruesas, con extensión del lóbulo tiroideo izquierdo al mediastino superior. Nódulo suprarrenal izquierdo sin cambios. Esqueleto torácico sin lesiones destructivas.

Impresión diagnóstica:
Severo enfisema pulmonar. Nódulos y opacidades pulmonares bilaterales, estables. Ateromatosis aortocoronaria. Bocio nodular endotorácico.